HALLAZGOS: Árbol traqueo-bronquial principal permeable. Parénquima pulmonar sin imágenes de condensación. Ha aumentado el fino retículo periférico con predominio en los segmentos basales posteriores de los lóbulos inferiores y las bronquiectasias por tracción. No se observa panal. Múltiples nódulos pleurales parietales y cisurales de hasta 7 mm de predominio derecho, no visibles en estudio previo. Otros pequeños nódulos bilaterales menores de 6 mm, sin cambios. Leve derrame pleural izquierdo y laminar derecho. Corazón de tamaño normal. Grandes vasos mediastínicos de trayecto y calibre normal. No se observa adenopatías. Linfonodo hiliar derecho calcificado. No identifico lesiones óseas traumáticas ni destructivas. Cambios degenerativos de la columna dorsal media. Cambios postquirúrgicos de mastectomía derecha. Pequeños clips metálicos en la mama izquierda. Catéter venoso central izquierdo con extremo en vena cava superior.
IMPRESIÓN: Aparición de nódulos pleurales bilaterales y de leve derrame pleural izquierdo, inespecíficos. Progresión de la enfermedad pulmonar difusa, con algunos elementos de fibrosis, con patrón de posible UIP.